Informe de TC de tórax

Hallazgos:
Pulmones bien insuflados. Aumento de la atenuación con patrón en vidrio esmerilado de predominio central y respeto de la periferia, principalmente de lóbulos superiores, menor compromiso del lóbulo medio y língula, mayor a derecha, Leve derrame pleural bilateral mayor a derecha, asociado a mínima condensación secundaria. Árbol tráqueo-bronquial principal permeable. Grandes vasos mediastínicos de trayecto y calibre normal. No se observa linfonodos mediastínicos aumentados de tamaño. Corazón de tamaño normal. En cortes de abdomen se identifica un cálculo de 16 mm de diámetro probablemente a nivel del cístico. Vesícula biliar parcialmente visualizada, impresiona sobredistendida y con liquido perivesicular. Leve cantidad de líquido libre perihepático y laminar peripancreático.

Impresión:
Aumento de la atenuación con patrón en vidrio esmerilado de predominio en lóbulos superiores, que entre los diagnósticos diferenciales se debe considerar hemorragia alveolar versus edema intersticial. Leve derrame pleural bilateral mayor a derecha. Signos sugerentes de colecistitis aguda con cálculo a nivel del cístico, que se sugiere estudiar con ecografía abdominal. Ascitis leve.